TC DE TÓRAX
HALLAZGOS: Árbol traqueo-bronquial principal permeable, con paredes bronquiales engrosadas. Persiste el engrosamiento pleural en región apical bilateral de aspecto residual, sin cambios. Moderado enfisema paraseptal asociado a bulas apicales de hasta 37 mm a derecha. Han disminuido las opacidades centrolobulillares con morfología en “árbol en brote” en lóbulos inferiores y superiores, persisten de menor cuantía junto a los focos de relleno alveolar en lóbulo medio y língula. Opacidad pulmonar focal en el segmento apicoposterior de lóbulo superior izquierdo de 18 mm (imagen 55), sin cambios. Superficies pleurales y pericardio sin alteraciones. Corazón de tamaño normal. Ateromatosis calcificada aortica y coronarias. Grandes vasos mediastínicos de trayecto y calibre normales. No se observan linfonodos mediastínicos aumentados de tamaño. Esqueleto torácico sin lesiones traumáticas ni infiltrativas evidentes.
IMPRESIÓN DIAGNÓSTICA: Disminución de los signos de bronquiolitis infecciosa bilateral, con persistencia del compromiso inflamatorio de la vía aérea distal en el lóbulo medio y língula. Considerar dentro de los diagnósticos diferenciales Micobacterias atípicas Opacidad pulmonar focal de lóbulo superior izquierdo, sin cambios respecto a estudio previo. Moderado enfisema pulmonar. Ateromatosis aortocoronaria.